Informe de TC de tórax

Descripción de hallazgos:
Vía aérea principal permeable. Se ha retirado el tubo traqueal. Significativa disminución de opacidades pulmonares, imágenes residuales lineales de predominio basal, y vidrio esmerilado tenue de predominio en lóbulos superiores, asociado a bronquiectasias por tracción como signo de organización. No se ha desarrollado derrame pleural. Grandes vasos mediastínicos de trayecto y calibre normal. Catéter venoso subclavio izquierdo con extremo distal insinuado en vena braquicefálica izquierda. Corazón de tamaño normal, no se observa derrame pericárdico. Linfonodos mediastínicos de tamaño normal. No se observa lesiones óseas de aspecto agresivo. Se ha retirado sonda enteral. Contenido denso vesicular.

Impresión:
Significativa disminución de las opacidades pulmonares, opacidades residuales con signos de organización.